TC de tórax
Hallazgos: Insuflación pulmonar adecuada. Arbol tráqueo bronquial principal permeable. Densidades irregulares periféricas en el lóbulo superior derecho, posiblemente secuelas de neumonía actínica. No se observan nódulos pulmonares. Arbol tráqueo bronquial principal permeables. Las estructuras vasculares mediastínicas no presentan alteraciones. Tronco de la arteria pulmonar de calibre normal. No se observa defecto de llene sugerente de trombo. No se observa derrame pleural. Cámaras cardíacas de tamaño normal.